TC de tórax
Descripción de hallazgos: Árbol traqueo-bronquial principal permeable. Opacidad nodular de 12 mm en segmento basal lateral del lóbulo inferior derecho (imagen 234). Opacidad en vidrio esmerilado mal definida de 20 mm en segmento anterior del lóbulo superior izquierdo (imagen 68) Nódulos de 3 y 4 mm en segmento posterior de lóbulo superior derecho (imagenes 70 y 65). Nódulo de 3 mm en segmento anterior del lobulo superior izquierdo (imagen 95). Nódulo de 5 mm adyacente a la cisura menor (imagen 146) y de 5 mm en cisura mayor (imagen 191). Otros nódulos de 4 y 7 mm adyacentes a la cisura mayor izquierda. (imagen 69). Nódulo de 7 mm en segmento basal anteromedial del lóbulo inferior izquierdo (imagen 221). Superficies pleurales y pericardio sin alteraciones. Corazón de tamaño normal. Tronco venoso innominado izquierdo de curso retroaórtico. Restos de grandes vasos mediastínicos de trayecto y calibre normales. No se observa linfonodos mediastínicos aumentados de tamaño. Esqueleto torácico sin lesiones traumáticas ni destructivas.
Impresión: Opacidad en vidrio esmerilado izquierdo y nódulo sub sólido derecho que pueden ser de origen inflamatorio-infeccioso. Nódulos pulmonares bilaterales de naturaleza indeterminada, en su mayoría no visibles en imágenes resumen disponibles de estudio previo.